Hallazgos: Se logra adecuado contraste a nivel de arteria pulmonar y ramas segmentarias. No se observan defectos de llene sugerentes de trombos. Arteria pulmonar a nivel de la bifurcación de calibre normal. Cámaras cardiacas de tamaño normal, sin desviación de septo y con relación VD/VI menor a 1. Árbol tráqueo-bronquial principal permeable. Grandes vasos mediastínicos de trayecto y calibre normal. identificándose placas cálcicas parietales en arteria innominada y aorta. Opacidades lineales parenquimatosas en ambos vértices pulmonares, algunas de base pleural y retracción central peribroncovascular asociado a disminución de volumen en LSD, de aspecto residual. No se observan imágenes de condensación. Nódulos pulmonares, sin cambios respecto a examen previo. No se observa derrame pleural. No se observa linfonodos mediastínicos aumentados de tamaño. Nódulo tiroideo derecho y gruesa calcificación en lóbulo tiroideo izquierdo , sin cambios
Impresión diagnóstica: Examen negativo para tromboembolismo pulmonar. Nódulos pulmonares bilaterales, de naturaleza indeterminada, sin cambios. Nódulo tiroideo derecho y calcificación tiroidea izquierda. Ateromatosis calcica aórtica.